Hallazgos: Árbol traqueo-bronquial principal permeable, con engrosamiento de las paredes bronquiales. Focos de vidrio esmerilado en el lóbulo inferior derecho, en los segmentos posteriores. Atelectasias en banda en segmentos posteriores bilaterales. No se observan imágenes de condensación ni nódulos. Superficies pleurales y pericardio sin alteraciones. Corazón de tamaño normal. Grandes vasos mediastínicos de trayecto y calibre normales. No se observan linfonodos mediastínicos aumentados de tamaño.
Impresión: Focos de vidrio esmerilado del lóbulo inferior derecho, considerar origen infecciosa. Atelectasias en banda en segmentos posteriores bilaterales.